TOMOGRAFÍA COMPUTADA DE TÓRAX
DESCRIPCIÓN DE HALLAZGOS: Vía aérea principal permeable. No se observa condensaciones ni derrame pleural. Nódulos pulmonares sólidos de 7 mm en el segmento apical del lóbulo superior derecho, de 10 mm en el segmento anterior del lóbulo superior derecho, otro nódulo sólido de 7 mm en el segmento posterior del mismo lóbulo, de 13 mm en la língula y de 10 mm en el segmento apicoposterior del lóbulo superior izquierdo, ninguna estaba presente en examen previo. Grandes vasos mediastínicos de calibre normal, calcificaciones parietales en aorta y los troncos supraaórticos. Corazón de tamaño normal. Calcificaciones en arterias coronarias. No se observan adenopatías. Sonda enteral avanzada a estómago. Esqueleto torácico sin lesiones.
IMPRESIÓN: Nódulos pulmonares bilaterales sugerentes de implantes secundarios. Ateromatosis aortocoronaria.